Informe de TC de tórax
Hallazgos: Examen limitado por artefacto de movimiento, con adecuada opacificación de la arteria pulmonar y sus ramas. No se observan defectos de llene en el árbol arterial pulmonar compatibles con trombos. Tronco de la arteria pulmonar de 24 mm de diámetro. Cámaras cardiacas de tamaño conservado, con relación VD/VI < 1. Marcapaso ubicado en hemitórax derecho, con electrodos con extremos distales en aurícula y ventrículo derecho respectivamente. Grandes vasos mediastínicos de calibre y trayectos conservados. Ateromatosis cálcica aorto-coronaria. Calcificaciones en plano valvular aórtico. No se observan linfonodos mediastínicos aumentados de tamaño. Leve engrosamiento pleural difuso asociado a derrame pleural bilateral leve a moderado, de bordes convexos y componente intracisural, con signos de loculación. Pericardio sin alteraciones. Esternotomía con alambres adecuadamente alineados, sin signos de fracturas. Árbol traqueo-bronquial principal permeable. Pulmones adecuadamente insuflados, sin imágenes de condensación ni nódulos. Esqueleto torácico sin lesiones traumáticas ni infiltrativas evidentes. Engrosamiento de aspecto neoplásico de colon descendente. Lesiones hipodensas de densidad de agua intraabdominales, la mayor de ellas en retroperitoneo en el espacio pararrenal anterior a derecha, mide 81 x 33 mm.
Impresión diagnóstica: Examen limitado, sin evidencias de tromboembolismo pulmonar. Ateromatosis aorto-coronaria. Bandas atelectásicas bibasales. Derrame pleural moderado bilateral con signos sugerentes organización. Engrosamiento parietal de aspecto neoplásico de colon descendente. Imágenes de aspecto quístico retroperitoneales.